TC DE TÓRAX
DESCRIPCIÓN DE HALLAZGOS: Se observa una voluminosa masa en el mediastino anterior, heterogénea con algunas áreas hipodensas sugerentes de necrosis, mide aproximadamente 14 x 6 x 12 cm en sus ejes mayores, impresiona englobar el pericardio y extenderse caudalmente a ambas pleura parietales, con mayor compromiso a izquierda, no presenta infiltración aparente de vasos mediastínicos. Adenopatías paracardíacas y supraclaviculares izquierdas de hasta 13 mm de diámetro menor. Moderado derrame pleural izquierdo. Corazón de tamaño normal. Leve derrame pericárdico. Grandes vasos mediastínicos de calibre y trayecto conservados. Escasa ateromatosis calcificada en el arco aórtico. Árbol traqueo-bronquial principal permeable. Atelectasia parcial del lóbulo inferior izquierdo. Pulmones sin imágenes de condensación. Engrosamiento septal con áreas de vidrio esmerilado y presencia de opacidades nodulares de hasta 6 mm, principalmente en el lóbulo superior izquierdo. Esqueleto torácico sin lesiones óseas traumáticas ni infiltrativas evidentes.
IMPRESIÓN: Voluminosa masa del mediastino anterior que plantea como primera posibilidad un Linfoma, se asocia a adenopatías supraclaviculares y paracardíacas, y engrosamiento septal en el lóbulo superior izquierdo que puede corresponder a congestión linfática o linfangitis carcinomatosa. Moderado derrame pleural izquierdo. Leve derrame pericárdico.